TC DE TÓRAX
DESCRIPCIÓN DE HALLAZGOS: Se logra adecuado contraste a nivel de arteria pulmonar y ramas segmentarias. Defecto de llene en arteria segmentaria de segmento superior del lóbulo inferior derecho, y del basasl medial, del basal posterior, este último con compromiso excentrico y con flujo distal que pudiera hablar de cronicidad. Arteria pulmonar a nivel de la bifurcación de calibre normal. Cámaras cardiacas de tamaño normal, sin desviación de septo y con relación VD/VI menor a 1. Árbol tráqueo-bronquial principal permeable. Grandes vasos mediastínicos de trayecto y calibre normal. La vena cava inferior a su llegada y la aurícula izquierda están colapsadas por masa hepática que las comprime en forma extrínseca. Pulmones bien insuflados, sin imágenes de condensación. Atelectasias lineales subsegmentarias bibasales. No se observa derrame pleural. No se observa linfonodos mediastínicos aumentados de tamaño.
IMPRESIÓN: TEP subegmentarios con signos de cronicidad del los segmentos basales y superior del LID. Compresión de aurícula derecha y vena cava inferior por masa hepática. Atelectasias bi basales.